Informe de TC de tórax

Hallazgos:
Tráquea y bronquios principales permeables. En el parénquima pulmonar no se observan nódulos ni signos de compromiso intersticial. Grandes vasos de configuración y calibre conservado. No se observan linfonodos hiliares o mediastínicos aumentados de tamaño. Corazón de tamaño normal. Superficies pleurales normales.

Impresión:
Examen sin evidencias de diseminación secundaria intratorácica.